Tomografía computada de tórax
Hallazgos: Árbol traqueobronquial principal permeable. Algunas opacidades en tenue vidrio esmerilado centrolobulillares y periféricas en el segmento posterior del lóbulo superior derecho, sin variaciones. Opacidades reticulares periféricas y de predominio subpleural en ambos lóbulos inferiores, de predominio derecho, y en menor medida en el segmento anterior del lóbulo superior izquierdo, que no presentan progresión respecto estudio previo. No se observa panalización. Banda atelectásica subsegmentaria basal derecha, sin cambios. No han aparecido focos de condensación ni nódulos de aspecto sospechoso. Sin derrame pleural ni engrosamientos pleurales. Grandes vasos mediastínicos de trayecto y calibre habitual. Corazón de tamaño normal, sin derrame pericárdico. No han aparecido adenopatías en el mediastino. Esqueleto óseo sin lesiones de aspecto agresivo. Reservorio de quimioterapia en hemitórax derecho con catéter venoso central yugular derecho con extremo distal en vena cava superior.
Impresión: Estudio sin evidencia diseminación secundaria de primario conocido.